INFORME DE TC DE TÓRAX

HALLAZGOS:
Arteria pulmonar de calibre normal. No se observa defectos de llene en el árbol arterial pulmonar. Cámaras cardíacas de tamaño conservado, con evaluación ventrículo derecho - ventrículo izquierdo menor de 1. Grandes vasos mediastínicos de calibre y trayecto conservado. El tronco de la arteria pulmonar mide 25 mm de diámetro, la aorta ascendente mide 31 mm y la descendente 24 mm. troncos supraaórticos sin alteraciones el segmento evaluado. No se observa engrosamiento de la pared de los vasos evaluados. Calcificación moderada de los tres vasos coronarios. No se observa linfonodos mediastínicos aumentados de tamaño. Superficies pleurales y pericardio sin alteraciones. Árbol tráqueo-bronquial principal permeables. Pulmones adecuadamente insuflados, sin imágenes de condensación ni nódulos mayores a 4 mm. Esqueleto torácico sin lesiones traumáticas ni infiltrativas evidentes.

IMPRESIÓN DIAGNÓSTICA:
Ateromatosis calcificada de arterias coronarias.